Informe de TC de tórax

Antecedentes:
TEP conocido. Completar estudio.

Hallazgos:
Examen técnicamente adecuado, con buena opacificación de la arteria pulmonar y sus ramas. Defecto de llene hipodenso que compromete la arteria lobar inferior izquierda y sus ramas, que se asocia una condensación basal ipsilateral y en la língula. Otros defectos de llene hipodensos en el tronco de la arteria pulmonar derecha ubicado en el origen de la arteria lobar media y superior; y en la arteria interlobar, compatible con trombos agudos. Tronco de la arteria pulmonar de 36 mm de diámetro con relación arteria pulmonar/ aórtica mayor a 1. Cámaras cardiacas de tamaño conservado, con relación VD/VI < 1. Árbol traqueo-bronquial principal permeable. Bandas atelectasias bibasales subsegmentarias. No se observan linfonodos mediastínicos mayores 10 mm. En el esqueleto torácico no se observan lesiones traumáticas ni destructivas.

Impresión:
Tromboembolismo pulmonar bilateral central y segmentarios de aspecto agudo, sin signos de sobrecarga ventricular. Focos de condensación izquierda que corresponden a infarto o hemorragia. Signos de hipertensión pulmonar.